Tomografía computada de tórax

Hallazgos:
Árbol traqueo-bronquial principal permeable. Nódulo bilaterales de hasta 3 mm. Nódulo de 6 mm en el segmento basal lateral del LII (imagen 120). Nódulo de 6 mm en el segmento basal posterior del LII (imagen 111). Todos los nódulos visibles en estudio anterior, sin variaciones. No se observa derrame pericárdico. Quiste en el receso pericardiofrénico derecho, sin variaciones significativas. Corazón de tamaño normal. Grandes vasos mediastínicos de trayecto y calibre normales. No se observan linfonodos mediastínicos aumentados de tamaño. Esqueleto torácico sin lesiones traumáticas ni infiltrativas evidentes.

Impresión:
Nódulos pulmonares bilaterales de naturaleza indeterminada, sin cambios significativos desde Abril de 2014. Quiste pericárdico derecho.